TC de tórax

Hallazgos:
Árbol tráqueo-bronquial principal permeable. Grandes vasos mediastínicos de trayecto y calibre normal. Calcificaciones parietales aórticas. Linfonodos mediastinicos aortopulmonares y paratraqueales inferiores bilaterales discretamente aumentados de tamaño. Linfonodos hiliares bilaterales discretamente aumentados de tamaño (10 mm). Enfisema paraseptal escaso en ambos lóbulos superiores. Dos nodulos solidos de 3 mm en el segmento apicoposterior del LSI (imagen 33). Nodulo solido de 4 mm en el segmento superior del lóbulo inferior derecho (imagen 67). Nodulo solido de 5 mm en el segmento lateral del lóbulo medio (imagen 79) Densidades reticulares intralobulillares y vidrio esmerilado en la periferia de los segmentos basales del lóbulo inferior derecho, asociado a una pequeña zona de fibrosis cortical y enfisema paraseptal No se observa derrame pleural. No se observa linfonodos mediastínicos aumentados de tamaño. Corazón de tamaño normal.

Impresión:
Adenopatías hiliares y mediastinicas. Escaso enfisema paraseptal. Densidad focal reticular y en vidrio esmerilado en el lóbulo inferior derecho de naturaleza inespecíica,